TOMOGRAFÍA COMPUTADA DE TÓRAX
HALLAZGOS: Leve neumomediastino y enfisema de las partes blandas de la pared torácica anterior y cervical en contexto postquirúrgico. Tubos de drenaje pleural bilaterales subxifoideos, el derecho proyectado en la cisura mayor y el izquierdo anterosuperior. También se identifica otro tubo de drenaje mediastínico. Catéter venoso central yugular derecho, con extremo distal a la vena cava superior. Sutura metálica de esternotomía bien alineada. Aorta torácica de calibre y trayecto conservados en todos sus segmentos. Prótesis de aorta ascendente, tiene un diámetro de 32 mm. El origen de las arterias coronarias es normal, permeables en su segmento proximal. Tronco de la arteria pulmonar mide 21 mm, sin trombos en sus ramas principales. Corazón de tamaño normal. Placas calcificadas de arterias coronarias. Prótesis metálica valvular aórtica. No se observa colecciones valvulares ni periprotésicas. Mínimo derrame pericárdico, en el receso superior, con densidad hemática, también en contexto postquirúrgico. Leve derrame pleural bilateral asociado a atelectasias segmentarias bibasales. Burbujas de gas en el espacio pleural anterior bilateral. Leve engrosamiento septal liso y del intersticio axial, asociado a vidrio esmerilado perihiliar. Linfonodos mediastínicos de tamaño normal. Vía aérea principal permeable. Tubo traqueal con extremo distal de 38 mm de la carina. Esqueleto torácico sin lesiones destructivas Disminución difusa de la densidad hepática. Engrosamiento parietal e hipercaptación de la mucosa del ángulo hepático del colon.
IMPRESIÓN: Cambios postquirúrgicos de reemplazo valvular aórtico y de aorta ascendente, con leve neumomediastino y mínimo derrame pericárdico. Leve derrame pleural bilateral. Algunos signos de congestión pulmonar. Ateromatosis aortocoronaria. Esteatosis hepática difusa. Algunos signos de colitis ascendente.